TC DE TÓRAX
DESCRIPCIÓN DE HALLAZGOS: Traquea y bronquios principales permeables. Leve engrosamiento bronquial basal bilateral. Se observan algunos quistes en las regiones inferiores que impresionan corresponder a enfisema, sin embargo además se aprecia signos de una enfermedad intersticial caracterizada por reticulares periféricas bilaterales de predominio en lóbulos inferiores, asociadas a bronquioloectasias por tracción, algunas áreas de vidrio esmerilado y leve panal. Atelectasias cicatriciales en ambos ápices. Vidrio esmerilado focal en el LM que puede corresponder a un foco inflamatorio aislado o estar en el contexto de su enfermedad intersticial. No se aprecia derrame pleural. Corazón de tamaño normal. Pericardio sin alteraciones. Grandes vasos mediastínicos de calibre normal. El tronco de la arteria pulmonar mide 22 mm. Linfonodos paratraqueales inferiores bilaterales aumentados de tamaño, de hasta 13 mm. No se visualizan lesiones óseas destructivas.
IMPRESIÓN: Hallazgos compatibles con enfermedad pulmonar intersticial con elementos de fibrosis, sin patrón típico de neumonia intersticial usual. Fibrosis apical bilateral. Enfisema pulmonar. Atelectasias apicales de aspecto cicatricial.